INFORME DE TC DE TÓRAX
DESCRIPCIÓN DE HALLAZGOS: Tráquea y bronquios principales permeables. Tapones mucosos en los bronquios para el segmento anterior del lóbulo superior derecho, segmento lingular y segmento basal anterior derecho y basal posterior izquierdo. Focos de condensación peribronquiales en segmento anterior del lóbulo superior derecho, y língula. Opacidad nodular de forma irregular en el lóbulo inferior izquierdo, de aproximadamente 16 mm (imagen 256). Nódulos centrolobulillares, algunas con morfología en árbol en brote, especialmente basal posterior izquierdo. Atelectasia cicatricial del lóbulo medio. Superficies pleurales y pericardio sin alteraciones. No se observa derrame. Cardiomegalia global. Dilatación del tronco de la arteria pulmonar mide 30 mm de diámetro. Restantes grandes vasos mediastínicos de calibre y trayecto normal. Ateromatosis aórtica. No se observan linfonodos mediastínicos aumentados de tamaño. No se observan lesiones óseas destructivas.
IMPRESIÓN: Opacidad nodular del lóbulo inferior izquierdo de naturaleza incierta, se sugiere controlar con tomografía computada en dos a tres meses para valorar su evolutividad. Focos de condensación y bronquiolitis bilaterales, de predominio en segmento anterior del lóbulo superior derecho y língula, de aspecto inflamatorio infeccioso, entre las posibles etiologías considerar infección por micobacteria no atípico. Cardiomegalia. Signos de hipertensión pulmonar. Ateromatosis aórtica.